Descripción de hallazgos:
Se observan fracturas costales izquierdas cabalgadas del arco posterior de la cuarta a la octava y rasgo de fractura no desplazado desde la quinta hasta la séptima en su aspecto más proximal a nivel de articulación costo vertebral. Se observa extenso edema del plano subcutáneo de la pared torácica adyacente a las fracturas costales. Leve neumotórax izquierdo. No se observan signos de derrame pleural. Corazón de tamaño conservado. Estructuras metálicas en relación a by pass coronario. No se observan signos de derrame pericárdico. No se identifican linfonodos mayores a 10 mm. Aorta de trayecto y calibre habitual, con algunas placas de ateroma cálcico. No se identifican focos sugerentes de contusión pulmonar. No se observan nódulos pulmonares. Arbol traqueobronquial principal permeable.

Impresión:
Tórax volante a izquierda asociado a mínimo neumotórax y enfisema de la pared torácica adyacente.